TC de tórax

Descripción de hallazgos:
Artefactos por movimiento respiratorio. Árbol traqueobronquial principal permeable. No se observa imágenes de condensación. Se ha resuelto el derrame pleural, actualmente laminar y las atelectasias pasivas bibasales, haciéndose evidentes dos nódulos sólidos de 9 y 8 mm en el segmento basal posterior del LID (Imágenes 150 y 169). Nódulos de 4mm en el segmento anterior del LSI (Imagen 77) y de 2 mm en el segmento apical del lóbulo superior derecho, sin cambios. Nódulos calcificados izquierdos de hasta 7 mm, benignos. Engrosamiento septal liso y del intersticio axial bibasal. Corazón de tamaño aumentado a expensas de las aurículas. Se ha resuelto el derrame pericárdico. Persiste el aumento de calibre del tronco de la arteria pulmonar, mide 40 mm de diámetro. Resto de grandes vasos de calibre y trayecto conservados. Ateromatosis calcificada aórtica, coronaria y de vasos supraaórticos. Linfonodos mediastínicos de tamaño normal. Nódulos hipodensos tiroideos izquierdos de hasta 8 mm. Cambios degenerativos en articulaciones glenohumerales. Imágenes compatibles con hemangiomas en los cuerpos vertebrales T5, T7, T10, T12 y T13. Esqueleto torácico sin lesiones infiltrativas evidentes. Catéter venoso subclavio derecho, con extremo distal en aurícula derecha.

Impresión:
Nódulos pulmonares de origen indeterminado. Cardiomegalia. Signos de hipertensión pulmonar y algunos signos de congestión pulmonar. Resolución del derrame pleural. Ateromatosis calcificada aórtica y de vasos coronarios. Nódulos tiroideos.